HALLAZGOS: Opacidades en vidrio esmerilado parchadas bilaterales en ambos lóbulos superiores. Condensaciones en ambos lóbulos inferiores. Moderado derrame pleural bilateral. Corazón aumentado de tamaño, con dilatación bi-auricular . Grandes vasos mediastínicos de calibre conservado. Tronco de la arteria pulmonar mide 29 mm. Placas de ateroma calcificado en arterias coronarias. No se identifica linfonodos mediastínicos aumentados de tamaño. Se observa una sonda enteral con su extremo a nivel del estómago.
IMPRESIÓN DIAGNÓSTICA: Condensación de ambos lóbulos inferiores. Moderado derrame pleural bilateral. Cardiomegalia con dilatación bi-auricular . Arterioesclerosis de arterias coronarias. Opacidades en vidrio esmerilado en ambos lóbulos superiores, que pueden tener origen inflamatorio infeccioso.